Hallazgos:
Árbol traqueo bronquial principal permeable. Parénquima pulmonar sin imágenes de condensación. Dos nódulos sólidos en el lóbulo inferior izquierdo, el mayor en el segmento basal lateral que mide 5 mm. Bandas atelectásicas bibasales. Corazón de tamaño normal. no se observa derrame pericárdico. Grandes vasos mediastínicos de trayecto y calibre normales. Ateromatosis calcificada del cayado aórtico y sus ramas coronarias y del origen de las supraaórticas. No se observan placas de calcio en la aorta ascendente, No se observan linfonodos mediastínicos aumentados de tamaño. No se observa derrame pleural. Fractura costal antigua de la onceava costilla izquierda. Pequeño nódulo tiroideo hipodenso de 7 mm izquierdo. Lesión hipodensa en el lóbulo hepático izquierdo con aspecto de un quiste.

Impresión diagnóstica:
Nódulos pulmonares de aspecto indeterminado. Ateromatosis calcificada aortocoronaria. Nódulo tiroideo izquierdo.